Informe de TC de tórax
Hallazgos: Secuelas de TBC en lóbulos superiores con disminución de volumen y bronquiectasias en este lóbulo. Atelectasia cicatricial del lóbulo medio. Foco de ocupación del espacio aéreo con bronquiectasias cilíndricas, quísticas y atelectasia en el segmento basal posterior y lateral del LID. Numerosos nódulos centrolobulillares en el pulmón derecho, más destacados en lóbulo medio y lóbulo superior, algunos con morfología de árbol en brote. A izquierda también se observan aunque en menor número. No se observa derrame pleural ni neumotórax. La aorta ascendente mide 33 mm y la descendente 26 mm. El tronco de la arteria pulmonar principal mide 31 mm. Corazón aumentado de tamaño. Marcapaso-desfibrilador en la pared torácica superior izquierda, con coils de estimulación ubicado en vena cava superior y ventrículo derecho. Electrodos epicárdicos en el ventrículo izquierdo. Linfonodos mediastínicos de tamaño habitual.
Impresión: Los hallazgos descritos son compatibles con cambios cicatriciales predominantemente en pulmón derecho. Signos de bronquiolitis infecciosa que puede corresponder a una infección intercurrente o reactivación TBC.